Tomografía computada de tórax
Hallazgos: Artefactos de movimiento respiratorio. Traquea permeable, con traqueostomía bien situada. Leve disminución de calibre de los bronquios fuentes. Moderado derrame pleural bilateral, de mayor cuantía que en examen previo asociado a atelectasia pasiva en los lóbulos inferiores. No se observa neumotórax. Aorta permeable, con aorta ascendente aumentada de calibre hasta 42 mm y con extensas placas de ateroma parcialmente calcificadas parietales y en troncos supraaórticos. Arteria pulmonar aumentada de calibre, mide 37 mm a nivel del tronco. Corazón globalmente aumentado de tamaño. Calcificaciones en arterias coronarias y stent en coronaria derecha. Leve derrame pericárdico. Linfonodos mediastínicos de tamaño normal. Sonda enteral con extremo infradiafragmático.
Impresión: Moderado derrame pleural bilateral de mayor cuantía que en examen previo. Condensación y atelectasia en los lóbulos inferiores. Resto del estudio sin variaciones significativas.